HALLAZGOS: Vía aérea principal permeable, con algunas secreciones en el lumen de la tráquea. No se observa focos de condensación. Opacidad pleuropulmonar apical izquierda, con algunas calcificaciones gruesas, con retracción del parénquima adyacente. Leve enfisema pulmonar centrolobulillar. No se observa nódulos pulmonares de aspecto sospechoso. Pequeños nódulos calcificados bilaterales, benignos. Tenue patrón de atenuación en mosaico en el lóbulo superior izquierdo. No se identifica derrame pleural. Superficie pleural lisa. Grandes vasos mediastínicos permeables. Aumento de calibre del arco aórtico hasta 36 mm. Placas de ateroma parcialmente calcificadas aórticas y en troncos supraaórticos. El tronco de la arteria pulmonar mide 34 mm. Dilatación de arterias bronquiales desde el arco aórtico hasta 6 mm. Corazón aumentado de tamaño. No se observa derrame pericárdico. Calcificaciones en arterias coronarias. Tiroides con algunos pequeños nódulos hipodensos bilaterales. No se observa adenopatías mediastínicas. Pequeña hernia hiatal por deslizamiento. Esqueleto torácico sin lesiones traumáticas. Focos escleróticos en arcos costales bilaterales, que pueden corresponder a focos de enostosis.
IMPRESIÓN: Cambios de aspecto secuelar pleuropulmonares apicales izquierdos. Leve enfisema pulmonar. Dilatación del tronco de la arteria pulmonar, del arco aórtico y de arterias bronquiales. Ateromatosis aortocoronaria. Cardiomegalia. Pequeña hernia hiatal.